TC de tórax
Hallazgos: Se instaló una endoprótesis aórtica desde el origen de la arteria subclavia izquierda hasta la aorta ascendente proximal. El aneurisma esta trombosado por fuera de la prótesis. En cortes precoces se demuestra un endoleak (fuga) proximal de contraste con un laguna vascular pequeña que persiste en cortes tardíos. Las medidas de la aorta: · Anillo valvular: 25 mm. · Porción sinusal: 46 mm. · Aorta ascendente proximal: 47 mm. · Cayado aórtico: 60 mm (región del aneurisma) · Aorta descendente: 30 mm. Tronco supraaórticos permeables, de trayecto y calibre conservado. El tronco de la arteria pulmonar mide 30 mm. Placas de ateroma calcificadas aórticas, en arteria subclavia izquierda y coronarias. Tronco celíaco, arteria mesentérica superior y arterias renales con placas ateromatosas en su origen, sin estenosis significativas. Corazón aumentado de tamaño. Pericardio sin alteraciones. No se identifica linfonodos mediastínicos aumentados de tamaño. Árbol tráqueo bronquial principal permeable. No se observan focos de condensación ni nódulos sospechosos. Bandas atelectásicas subsegmentarias bi basales. Superficies pleurales sin alteraciones. Ascenso del hemidiafragma derecho, sin cambios.
Impresión: Control de aneurisma sacular de arco aórtico tratado con endoprotésis. Endoleak proximal (tipo Ia). Dilatación de la aorta ascendente sin cambios. Cardiomegalia.